TOMOGRAFÍA COMPUTADA DE TÓRAX

DESCRIPCIÓN DE HALLAZGOS:
Vía aérea principal permeable. No se identifica focos de condensación. Algunas opacidades en vidrio esmerilado basales bilaterales, posiblemente hipoventilatorias. No se observa nódulos sospechosos. Pequeño nódulo de 3 mm en segmento medial del lóbulo medio (imagen 138). No se identifica derrame pleural. Corazón de tamaño normal. No se observa derrame pericárdico. Grandes vasos mediastínicos de calibre normal. No se identifican linfonodos mayores de 10 mm Esqueleto torácico sin lesiones destructivas ni rasgos de fractura.

IMPRESIÓN:
Examen sin hallazgos de significado patológico.